Tomografía computada de tórax
Descripción de hallazgos: Examen técnicamente adecuado, con buena opacificación de la arteria pulmonar y sus ramas. No se observan defectos de llene en el árbol arterial pulmonar compatibles con trombos. Tronco de la arteria pulmonar de 27 mm de diámetro. Cámaras cardiacas de tamaño conservado, con relación VD/VI < 1. Grandes vasos mediastínicos sin alteraciones. No se observan linfonodos mediastínicos aumentados de tamaño. Superficies pleurales y pericardio sin alteraciones. Árbol traqueo-bronquial principal permeable. En el segmento basal lateral y posterior del lóbulo inferior derecho se observa opacidades en relleno alveolar y algunas atelectasias subsegmentarias.
Impresión diagnóstica: Examen negativo para tromboembolismo pulmonar. Opacidades en relleno alveolar en el lóbulo inferior derecho, que impresionan de origen inflamatorio-infeccioso.